TC de tórax
Hallazgos: Árbol traqueo-bronquial principal permeable. No se observa imágenes de condensación. Pequeños nódulos pulmonares de 4 y 2 mm en el segmento superior del LII (imagen 156) y apicoposterior del LSI (imagen 66) respectivamente, sin cambios significativos de tamaño al comparar con estudio de febrero de 2017. No han aparecido nuevos nódulos pulmonares. Opacidad nodular paracisural izquierda y de morfología poligonal, con las características de un linfonodo intrapulmonar, sin cambios. Calcificaciones puntiformes periféricas en el segmento basal anterior del LID, sin variaciones. Superficies pleurales y pericardio sin alteraciones. Corazón de tamaño normal. Calcificaciones en vasos coronarios. Grandes vasos mediastínicos de trayecto y calibre normales. Pequeñas placas calcificadas en arco aórtico. No se observa linfonodos mediastínicos aumentados de tamaño. Esqueleto torácico sin lesiones traumáticas ni infiltrativas evidentes.
Impresión: Pequeños nódulos pulmonares izquierdos, de carácter indeterminado, sin cambios. Ateromatosis aortocoronaria.